ANTECEDENTES CLÍNICOS:
Neoplasia de ovario. Control. Se compara con tomografía de septiembre de 1018.

HALLAZGOS:
No han aparecido focos de condensación ni nódulos en el parénquima. Superficies pleurales normales. Corazón y grandes vasos sin cambios. Linfonodos hiliares y mediastínicos de tamaño normal. Ha disminuido de tamaño los ganglios de la cadena mamaria derecha y paracardíaco, este último medía 8 mm en el eje menor y mide 6 mm en el control. Dos ganglios axilares derechos aumentados de aumento de tamaño, el mayor de ellos medía 15 mm y mide 17 mm en este control. Estructura ósea sin lesiones. Nódulo pectoral inferior derecho sin cambios.

IMPRESIÓN:
Disminución de tamaño de adenopatías de la cadena mamaria derecha y paracardíaco. Leve aumento tamaño inespecífico de ganglios axilares derechos. Resolución del derrame pleural.